Informe de TC de tórax

Hallazgos:
Árbol traqueo bronquial principal permeable. Patrón reticular bilateral de predominio periférico asociado a bronquiectasias por tracción de distribución parcheada que predomina en las regiones medias y superiores. En el lóbulo superior derecho se asocian a focos de relleno alveolar periférico y uno de ellos central. También se observa ocupación del espacio aéreo periférico en el lóbulo medio. Opacidades nodulares menores de 5 mm. No se observa derrame pleural. Grandes vasos de trayecto normal. El tronco de la arteria pulmonar mide 35 mm. Calcificaciones parietales aorticas. Corazón aumentado de tamaño. Pericardio sin alteraciones. Linfonodos mediastínicos de tamaño normal Espondilosis dorsal.

Impresión:
Signos de enfermedad pulmonar intersticial fibrosa sin características de UIP. Los focos de condensación posiblemente están en el contexto de su enfermedad intersticial o pueden corresponder a focos infecciosos. Se sugiere control. Tronco arteria pulmonar aumentada de calibre. Calcificaciones parietales aórticas